TC DE TÓRAX
HALLAZGOS: Lesión de partes blandas en mediastino visceral, de densidad homogénea, sin calcificaciones, que margina parcialmente la tráquea y parte del bronquio fuente derecho sin estenosarlos, extendiéndose caudalmente hasta la región subcarinal. Adenopatías paratraqueales derechas de hasta 16 mm e hiliares bilaterales de hasta 13 mm. Adenopatías cervicales inferiores bilaterales de hasta 13 mm. Algunos linfonodos axilares bilaterales aumentados de tamaño, los mayores de hasta 12 mm de diámetro axial, que conservan su hilio graso habitual. Vía aérea central principal permeable. Discreto engrosamiento bronquial central. No identifico focos de condensación ni nódulos pulmonares de aspecto sospechoso. Tenues opacidades nodulares, inespecíficas. Grandes vasos mediastínicos de calibre y trayecto conservado. Superficies pleurales y pericardio sin alteraciones. Grandes vasos mediastínicos de calibre y trayecto conservados.
IMPRESIÓN: Lesión mediastínica de partes blandas que también puede corresponder adenopatías confluentes. Considerar dentro de las posibilidades síndrome linfoproliferativo. Cambios fibróticos mediastínicos, parece menos probable. Adenopatías cervicales, axilares, paratraqueales e hiliares bilaterales.